Hallazgos: La aorta torácica es de calibre normal. La arteria pulmonar de calibre normal y permeable. Tronco supraaórticos de origen convencional y calibre convencional y calibre conservado. Vena cava superior e inferior permeables. Corazón de tamaño normal, no hay derrame pericárdico. La pared de la tráquea se ve menos engrosada que en el estudio previo, a modo de ejemplo a nivel del arco aórtico el espesor de la pared ha disminuido de 3 hasta 2 mm. Persiste estenosis relativa de la tráquea subglótica, y de ambos bronquios fuentes, mayor a izquierda, donde el lumen efectivo es de aproximadamente 2 mm mientras que el bronquio fuente derecho 3.5 mm. A nivel intrapulmonar los bronquios lobares se ven permeables, hay ocupación del lumen de algunos bronquios segmentarios por material mucoso. No hay evidencia de bronquiectasias. Atelectasias en segmentos basales de ambos lóbulos inferiores, a izquierda, asociada a finas calcificaciones. Derrame pleural laminar bilateral.
Impresión: Control de enfermedad de la vía aérea caracterizada por un aumento de grosor de la pared de la tráquea y los bronquios principales, y áreas de estenosis, con patrón sugerente de policondritis recidivante, y menor compromiso que en estudio previo. No se demostró compromiso de la pared de los grandes vasos. Atelectasia bibasal, derrame pleural laminar bilateral.